Informe de TC de tórax
Hallazgos: Vía aérea central permeable. Grandes vasos mediastínicos de trayecto y calibre conservados. Ateromatosis cálcica del arco aórtico y la aorta descendente. Silueta cardiaca de tamaño normal. No se observa derrame pericárdico. No se observan linfonodos mediastínicos aumentados de tamaño. Pulmones bien insuflados. No se observan imágenes de condensación ni nódulos. Bandas atelectásica subsegmentaria en base derecha. No se observa derrame pleural ni neumotórax.
Impresión diagnóstica: Ateromatosis cálcica aórtica.